Tomografía computada de tórax
Descripción de hallazgos: Árbol traqueo-bronquial principal permeable. Secreciones a nivel de la tráquea. Engrosamiento de las paredes bronquiales hacia los lóbulos inferiores con áreas de impactación mucosa, mayor hacia lóbulo inferior derecho, lo que no era visible en examen previo. Ha aparecido engrosamiento del intersticio peribroncovascular y septal liso más evidente en el lóbulo inferior derecho. Los pequeños focos pulmonares bilaterales no presentan variación. Ha aumentado el derrame pleural bilateral, apareciendo nuevos lóculos Corazón y grandes vasos mediastínicos sin cambios. Catéteres pig tail con extremo distal en ambas regiones basales de los hemitórax, aparentemente infradiafragmáticos. Vía venosa central yugular izquierda con extremo distal en vena cava superior. Sonda enteral avanzada a abdomen.
Impresión: Aumento del derrame pleural loculado bilateral. Signos de edema pulmonar, no visible en estudio previo. Impactación mucosa de vía aérea de los los lobulos inferiores